TC de tórax

Descripción de hallazgos:
Árbol traqueo-bronquial principal permeable. Leve engrosamiento bronquial perihiliar bilateral. Imágenes de impactación mucosa bronquial en bronquios segmentarios del lóbulo inferior izquierdo. Atelectasias pasivas subsegmentarias bibasales, de mayor tamaño a izquierda. No se identifican imágenes de condensación. Nódulo pulmonar calcificado en el segmento apical-posterior del LSI, de aspecto benigno. Superficies pleurales y pericardio sin alteraciones. Corazón de tamaño normal. Grandes vasos mediastínicos de trayecto y calibre normales. Ateromatosis cálcica de arterias coronarias, aorta torácica y abdominal y de la raíz de la arteria subclavia izquierda. No se observan linfonodos mediastínicos aumentados de tamaño. Acuñamiento del cuerpo vertebral de T12 compatible con fractura por aplastamiento.

Impresión:
Leve engrosamiento bronquial perihiliar bilateral, de aspecto inflamatorio. Impactación mucosa bronquial y atelectasia en ambos lóbulos inferiores mayor a izquierda. Ateromatosis cálcica de arterias coronarias.